INFORME DE TC DE TÓRAX

HALLAZGOS:
Árbol traqueo-bronquial principal permeable. Pulmones sin imágenes de condensación. Pequeños nódulos calcificados menores de 3 mm en el lóbulo inferior derecho (imágenes 108, 182 y 213) y en el lóbulo superior derecho (imagen 114), sin significado patológico. Superficies pleurales y pericardio sin alteraciones. No se observa derrame. Corazón de tamaño normal. Grandes vasos mediastínicos de trayecto y calibre normales. No se observan linfonodos mediastínicos aumentados de tamaño. Esqueleto torácico sin lesiones traumáticas ni infiltrativas actuales.

IMPRESIÓN DIAGNÓSTICA:
Examen sin hallazgos patológicos significativos.